Descripción de hallazgos:
Árbol traqueo-bronquial principal permeable. Pulmones adecuadamente insuflados, no se observan imágenes de condensación. Leve disminución de tamaño de los nódulo pulmonares respecto a estudio previo: pequeños nódulos sólidos de 3 mm (previamente medían 4 mm) en el segmento posterior del LSD (imagen 116) y en el segmento lateral del LM (imagen 167); nódulo parcialmente sólido de 5 mm (previamente medía 6 mm) en el segmento basal posterior del LII (imagen 222), y del nódulo sólido pericisural izquierdo de 10 mm (previamente de 12 mm) (imagen 204). No han aparecido otros nódulos. Cambios postquirúrgicos del LII. Superficies pleurales sin alteraciones, no se observa derrame pleural ni neumotórax. Corazón de tamaño normal. No se identifica derrame pericárdico. Grandes vasos mediastínicos de calibre y trayecto conservado. Reservorio de quimioterapia en región pectoral derecha con extremo del catéter en vena cava superior. No se observan linfonodos mediastínicos ni axilares aumentados de tamaño. Esqueleto torácico sin lesiones óseas traumáticas ni infiltrativas evidentes.

Impresión:
Discreta disminución en el tamaño de los nódulos pulmonares bilaterales. Resto del examen sin variaciones significativas.